Informe de TC de tórax
Antecedente clínico: Control TU pulmonar operado. Lobectomía media. No se observa alteración a nivel del muñón. No se observa linfonodos hiliares ni mediastínicos aumentados de tamaño. Densidades lineales de aspecto cicatricial en el segmento basal posterior del lóbulo inferior izquierdo con algunas estructuras bronquiales dilatada. Pequeños nódulos para cisurales a izquierda con aspecto de linfonodos (imagen 146), y pequeño nódulo lingular inferior de 4 mm, sin cambios (imagen 215). No se observa derrame pleural. Corazón de tamaño normal. Pericardio fino. Nódulos hepáticos hipodensos de aspecto quístico, sin cambios.